Tomografía computada de tórax
Descripción de hallazgos: Árbol traqueo-bronquial principal permeable. Pequeño foco de condensación lobulillar en el segmento superior del lóbulo inferior derecho y otros focos centrolobulillares mal definidos en ambos lóbulos inferiores. Superficies pleurales y pericardio sin alteraciones. Corazón de tamaño normal. Grandes vasos mediastínicos de calibre normal, permeables. Subclavia derecha de origen aberrante como variante anatómica. No se observan linfonodos mediastínicos aumentados de tamaño. Linfonodos axilares derechos aumentados en número y tamaño, hasta 12 mm. No se observan lesiones traumáticas ni infiltrativas en el esqueleto toráxico.
Impresión: Las opacidades descritas en los lóbulos inferiores posiblemente guardan relación con un proceso inflamatorio/infeccioso. Se sugiere controlar. Adenopatías axilares derechas.